Hallazgos:
Árbol tráqueo-bronquial principal permeable, con escasas secreciones endotraqueales. Grandes vasos mediastínicos de trayecto y calibre normal. Pulmones bien insuflados, sin imágenes de condensación. Nódulo de 5 mm en segmento basal posterior del lóbulo inferior izquierdo sin variaciones significativas. Nódulos subpleurales de 3 mm en segmento posterior del lóbulo superior derecho y el segmento anteromedial de lóbulo inferior izquierdo sin cambios. No se observa derrame pleural. No se observa linfonodos mediastínicos aumentados de tamaño. Corazón de tamaño normal. El esqueleto torácico no muestra lesiones sospechosas.

Impresión:
Control de Ca de recto sin cambios respecto a estudios anteriores.